Tomografía computada de tórax
Hallazgos: Arbol tráqueo-bronquial principal permeable. Pulmones adecuadamente insuflados, sin imágenes de condensación ni nódulos sospechosos. Superficies pleurales y pericardio sin alteraciones. Corazón de tamaño normal. Grandes vasos mediastínicos de trayecto y calibre normal. Esqueleto torácico sin lesiones óseas traumáticas ni destructivas.
Impresión: Sin hallazgos significativos.